Tomografía computada de tórax
Hallazgos: Masa pulmonar del segmento posterior del lóbulo superior derecho ha aumentado de tamaño, en el presente control presenta un diámetro de 47 mm, contactando ampliamente la pleura dorsal. Nódulo periférico del lóbulo medio de 5 mm (imagen 186), sin cambios. Enfisema pulmonar severo destructivo, voluminosa pulgada medial en lóbulo superior derecho. Opacidades en vidrio esmerilado mal delimitadas de predominio basal bilateral. No hay derrame, engrosamiento pleural, ni pericárdico. Corazón de tamaño normal, ateromatosis cálcica aórtica y coronaria. Adenopatía paratraqueal inferior derecha, y en hilio pulmonar derecho. Linfonodo de tamaño límite de la región subcarinal del mediastino. No observo adenopatías contralaterales. Se observan múltiples lesiones óseas líticas en el esqueleto torácico, destacando lesiones de cuerpos vertebrales D2 y D4.
Impresión diagnóstica: Masa pulmonar del lóbulo superior derecho sugerente de neoplasia broncogénica, de mayor tamaño. Adenopatías mediastínicas e hiliares. Múltiples implantes óseos. Enfisema pulmonar severo, las opacidades en vidrio esmerilado basales pueden representar neumonía descamativa.